Descripción de hallazgos: Árbol traqueo-bronquial principal permeable. Múltiples opacidades nodulares centrolobulillares mal definidas y tenues áreas en vidrio esmerilado de predominio hacia lóbulos superiores, con algunos nódulos con cavitación y respeto de los senos costofrénicos. Moderado enfisema paraseptal y centrolobulillar. Superficies pleurales y pericardio sin alteraciones. Corazón de tamaño normal. Grandes vasos mediastínicos de trayecto y calibre normales. Adenopatías hiliares bilaterales de hasta 13 mm. No se observan linfonodos mediastínicos aumentados de tamaño. Ateromatosis aórtica y de arterias coronarias. Lesión osteolítica con signos de fractura en el arco posterior del séptimo arco costal derecho. Nódulo tiroídeo izquierdo de 5 mm. En imágenes de abdomen superior se observa un quiste renal derecho de 12 mm.
Impresión: Los hallazgos descritos en el parénquima pulmonar son sugerentes de histiocitosis de células de Langerhans. Enfisema pulmonar. Adenopatías hiliares bilaterales. Ateromatosis aórtica y de arterias coronarias. Fractura en hueso patológico costal derecho. Considerar implante secundario. Pequeño nódulo tiroídeo izquierdo. Quiste renal derecho.